TC de tórax
Hallazgos: Examen técnicamente adecuado, con buena opacificación de la arteria pulmonar y sus ramas. No se observan defectos de llene en el árbol arterial pulmonar compatibles con trombos. Tronco de la arteria pulmonar de 25 mm de diámetro. Relación VD/VI < 1. Ambos valores en rango normal. Grandes vasos mediastínicos de trayecto y calibre normales. Ateromatosis aórtica. Corazón de tamaño normal. No se observa derrame pericárdico. Linfonodos mediastínicos de tamaño conservado. Nódulo tiroideo derecho de 25 mm. Leve derrame pleural bilateral. Árbol traqueo-bronquial principal permeable. Focos de condensación en segmentos basales posteriores de ambos lóbulos inferiores, con cavitación de 20 mm a derecha y dos cavitaciones de 16 mm a izquierda. Enfisema centrilobulillar de predominio en lóbulos inferiores, mayor a derecha. Esqueleto torácico sin alteraciones significativas.
Impresión: Examen sin evidencias de tromboembolismo pulmonar. Focos de condensación cavitados en ambos lóbulos inferiores. Enfisema centrilobulillar. Leve derrame pleural bilateral. Nódulo tiroideo.